HALLAZGOS:
Vía aérea principal permeable. Neumotórax laminar izquierdo. Se han retirado los tubos de drenaje pleurales y mediastínico. El derrame pleural bilateral actualmente es leve, persistiendo un pequeño componente intracisural, muestra algunas burbujas de gas en la regiones posteriores. Ya no hay realce de las hojas pleurales y ha mejorado la expansión del parénquima de los lóbulos inferiores y la língula. Leve cantidad de líquido pericárdico, sin realce del pericardio. Líquido y burbujas de gas de las partes blandas de la pared torácica anterior subxifoidea, en relación al trayecto del tubo mediastínico retirado. No se observa colecciones mediastínicas. Linfonodos mediastínicos, hiliares y axilares levemente aumentados de tamaño, aunque menores que en examen previo. Persiste enfisema de partes blandas de la pared torácica, mayor a derecha y algo mayor que en scanner previo. Resto sin variaciones significativas.